DESCRIPCIÓN DE HALLAZGOS: Vía aérea principal permeable. Persiste sin cambios significativos el retículo intralobulillar de predominio en tercio medio y región central de los campos pulmonares, asociado a vidrio esmerilado, bronquiectasias y bronquielectasias por tracción. No se observa panal. Engrosamiento septal bilateral de predominio a derecha. Signos de atrapamiento aéreo bilateral difuso. Bula subpleural en segmento basal posterior del lóbulo inferior derecho de13, sin cambios. Algunos pequeños nódulos intraparenquimatosos que no muestran variaciones. Ha aumentado el derrame pleural bilateral que es de cuantía leve. Corazón aumentado de tamaño a expensas de las cámaras izquierdas. Relación VD/VI menor a 1. No se observa derrame pericárdico. Calcificaciones coronarias, valvulares aórticas y del anillo mitral. Leve dilatación de la aorta ascendente, hasta 39 mm. Ateromatosis cálcica aórtica y de vasos supraaórticos. Tronco de la arteria pulmonar de calibre normal. Dilatación y defectos de llene hipodensos en los segmentos anterior de lóbulo superior derecho y medial del lóbulo medio compatibles con trombos. Linfonodos mediastínicos paratraqueales inferiores derechos aumentados de tamaño hasta 12 mm y paracardiaco derecho de hasta 5 mm, de menor tamaño que en estudio previo. Linfonodos hiliares derechos de hasta 10 mm. Signos de mastectomía izquierda. Esqueleto torácico sin lesiones infiltrativas evidentes.
IMPRESIÓN: Tromboembolismo pulmonar agudo segmentario derecho, sin signos de sobrecarga ventricular derecha. Enfermedad pulmonar difusa con fibrosis y signos de bronquiolitis constrictiva, que impresionan en contexto de enfermedad de base, sin cambios significativos respecto a examen previo. El engrosamiento septal pulmonar asociado puede traducir edema intersticial. Pequeños nódulos pulmonares sin cambios. Leve derrame pleural bilateral, de mayor cuantía. Adenopatías mediastínicas de menor tamaño. Cardiomegalia. Ateromatosis aortocoronaria.